TC de tórax

Hallazgos:
Aorta ascendente mide 28 mm y su porcion descendente alcanza los 25mm. No se observan imágenes sugerentes de disección, trombos ni hematomas intramurales. Arteria pulmonar a nivel de la bifurcación de calibre normal, mide 30 mm. No se observan defectos de llene sugerentes de trombos. Cámaras cardiacas de tamaño normal, sin desviación de septo y con relación VD/VI menor a 1. Árbol tráqueo-bronquial principal permeable. Pulmones bien insuflados, sin nódulos. Foco de condensacion periferico en segmento basal posterior de LII. Atelectasias planas bibasales. No se observa derrame pleural. No se observa adenopatias mediastínicas.

Impresión:
Examen sin signos de Disección aortica.